Descripción de hallazgos:
Vía aérea principal permeable. No se observa focos de condensación ni nódulos pulmonares mayores de 4 mm. No se observa derrame pleural. Grandes vasos mediastínicos permeables y de calibre normal. Corazón de tamaño normal. Linfonodos mediastínicos de tamaño normal. Linfonodo paracardiaco derecho de 5 mm. Esqueleto torácico sin lesiones destructivas.

Impresión:
Examen sin evidencias de diseminación de enfermedad de base.